Descripción de hallazgos:
El examen con adecuada opacificación del tronco de la arteria pulmonar con algunos artefactos de flujo, en estas condiciones no se identifican defectos de llene sugerentes de trombos. Árbol traqueobronquial principal permeable. Foco de condensación en segmento apicoposterior del lóbulo superior izquierdo, con un nivel hidroaéreo en su interior, de aspecto inflamatorio infeccioso. También se identifica otro pequeño foco de relleno alveolar en segmento basal posterior del lóbulo inferior derecho. No observo nódulos pulmonares sospechosos mayores de 5 mm. Algunas atelectasias subsegmentarias del lóbulo medio y língula. Superficie pleural y pericardio sin alteraciones. Corazón de tamaño normal. Grandes vasos mediastínicos de calibre y trayecto conservados. Linfonodos paraaórticos prominentes de hasta 9 mm en su eje corto. Esqueleto torácico sin evidencia de lesiones de aspecto agresivo

Impresión:
Examen sin evidencia de tromboembolismo pulmonar agudo. Extenso foco de condensación cavitado del segmento apicoposterior del lóbulo superior izquierdo, de aspecto inflamatorio infeccioso. Considerar entre los diagnósticos diferenciales TBC entre otros agentes oportunistas. Pequeño foco de relleno alveolar basal derecho.